Informe de TC de tórax
Hallazgos: Árbol traqueobronquial principal permeable. Engrosamiento difuso de las paredes bronquiales. No se identifican focos de condensación. Nódulo sólido de 3 mm en el segmento basal lateral del lóbulo inferior derecho (imagen 221), sin cambios respecto a estudio previo. Tenues opacidades en vidrio esmerilado peribroncovasculares en los segmentos basales del lóbulo inferior izquierdo, inespecíficas, que tampoco han variado. Banda atelectásica basal derecha. Leve enfisema paraseptal, de predominio en lóbulos superiores. Superficies pleurales sin alteraciones. Corazón de tamaño normal. Pericardio fino. Grandes vasos mediastínicos de calibre y trayecto normal. Tronco de arteria pulmonar mide 25 mm. Calcificaciones del plano valvular aórtico y coronaria izquierda. Ateromatosis cálcica aórtica y de troncos supraaórticos. No se observan adenopatías hiliares o mediastínicas. Esqueleto torácico visible sin lesiones de aspecto agresivo. Pequeña hernia hiatal por deslizamiento.
Impresión diagnóstica: Sin evidencia de diseminación torácica. Enfisema pulmonar. Ateromatosis aortocoronaria y supraaórtica.